Hallazgos:
En el mediastino posterior, anterior a la cuarta articulacion costovertebral derecha y adosada al cuerpo vertebral hay una lesion hipodensa ovalada de 15 mm. Árbol tráqueo-bronquial principal permeable. Grandes vasos mediastínicos de trayecto y calibre normales. Aorta ascendente mide 21mm. y su porción descendente alcanza los 19 mm. El tronco de la arteria pulmonar mide 23 mm. Pulmones bien insuflados, sin imágenes de condensación ni nódulos. Bandas atelectásicas subsegmentarias en ambos LLII. No se observa derrame pleural. No se observa linfonodos mediastínicos aumentados de tamaño. Corazón de tamaño normal.

Impresión:
Pequeña masa paravertebral que plantea lesión de origen neural, se podría mejorar caracterización con RM de columna dorsal contrastada.